Tomografía computada de tórax

Hallazgos:
Árbol traqueo-bronquial principal permeable. Pulmones adecuadamente insuflados, sin imágenes de condensación ni nódulos. Superficies pleurales y pericardio sin alteraciones. No se observa derrame pleural ni neumotórax. Corazón de tamaño normal. Grandes vasos mediastínicos de trayecto y calibre normales. No se observan linfonodos mediastínicos aumentados de tamaño. Esqueleto torácico sin lesiones destructivas ni rasgos de fractura. En los últimos cortes visibles del cuello, se aprecian algunas adenopatías submandibulares bilaterales, mayor a derecha de hasta 22 mm, parcialmente visible en este estudio.

Impresión diagnóstica:
TC de tórax sin hallazgos de significado patológico. Adenopatías cervicales, de naturaleza indeterminada.